Informe de TC de tórax

Hallazgos:
Árbol tráqueo-bronquial principal permeable. Grandes vasos mediastínicos de trayecto y calibre normal. Pulmones bien insuflados, sin imágenes de condensación. Nódulos calcificados de hasta 6 mm de aspecto benigno. Nódulos subpleurales de hasta 5 mm de aspecto benigno. Nódulo de 5 mm en segmento basal anteromedial de LII. Nódulo de 4 mm en segmento basal posterior de LII. Nódulo de 2 mm en segmento superior de LII. Nodulo de 3 mm en el segmento apicoposterior del LSI No se observa derrame pleural. No se observa linfonodos mediastínicos aumentados de tamaño. Corazón de tamaño normal.

Impresión:
Pequeños nódulos pulmonares de naturaleza indeterminada.